INFORME DE TC DE TÓRAX

HALLAZGOS:
Tráquea y bronquios permeables, de calibre conservado. Opacidades hipoventilatorias basales posteriores bilaterales. No se observa derrame pleural. La aorta ascendente mide 38 mm y la aorta descendente 25 mm. El tronco de la arteria pulmonar principal mide 30 mm. Placas calcificadas en la pared aórtica. Corazón de tamaño normal. Pericardio sin alteraciones. Linfonodos hiliares de tamaño normal. Linfonodo paraórtico levemente aumentado de tamaño (9 mm). No se observan signos de tromboembolismo.

IMPRESIÓN:
Opacidad hipoventilatorias basles posteirior. Ateroesclerosis aórtica.